TC de tórax
Descripción de hallazgos: Árbol tráqueo-bronquial principal permeable. Tubo endotraqueal con su extremo distal a 3,8 cm de la carina. Grandes vasos mediastínicos de trayecto y calibre normal. Calcificaciones parietales aorticas. Pulmones hipoinsuflados. Condensación en segmentos basales de ambos lóbulos inferiores y superior del inferior derecho. Nódulo de 4 mm de diámetro en segmento anterior del lóbulo superior izquierdo. Nódulos de 3 y 5 mm de diámetro en segmento posterior del lóbulo superior derecho. Se observa derrame pleural bilateral mayor a derecha. No se observa linfonodos mediastínicos aumentados de tamaño. Corazón de tamaño normal.
Impresión diagnóstica: Derrame pleural bilateral Condensación de segmentos basales de ambos lóbulos inferiores. No es posible precisar si corresponde a atelectasia pasiva o focos neumonicos. Nódulos en segmentos descritos de naturaleza indeterminada.